Tomografía computada de tórax

Descripción de hallazgos:
Árbol traqueobronquial principal permeable. No se observan imágenes de condensación. Pequeñas imágenes lineales parenquimatosas densas de aspecto cicatricial en lóbulo medio. No se observa derrame pleural ni neumotórax. Grandes vasos mediastínicos de calibre y trayecto normales. Corazón de tamaño normal. No se observa derrame pericárdico. Linfonodos mediastínicos de tamaño normal. Nódulo tiroideo izquierdo heterogéneo de 16 mm, sin cambios con respecto a examen previo.

Impresión:
Examen sin cambios significativos.